HALLAZGOS:
Arbol traqueobronquial principal permeable. En el segmento superior del lóbulo inferior derecho se observa un nódulo adosado a la pleura, que mide 5 mm, no calcificado. No observo foco de condensación ni signos de enfermedad pulmonar intersticial. En mediastino se observan linfonodos aumentados de tamaño en ubicación subcarinal, hasta 11 mm. y en el hilio derecho, de 10 mm. Aorta y arteria pulmonar de calibre normal. Corazón de tamaño normal. No observo alteraciones pericárdicas. Hay algunos linfonodos que si bien son de tamaño normal presentan pérdida del hilio adiposo y discreto aumento de la densidad del tejido adiposo perinodal en la axila derecha.

IMPRESIÓN:
Pequeño nódulo pulmonar de aspecto tomográfico indeterminado. Linfonodos levemente aumentados de tamaño en mediastino e hilio pulmonar derecho. Adenopatía axilar derecha.